Hallazgos:
Árbol traqueo-bronquial principal permeable. Pulmones sin imágenes de condensación. Se observa dos nódulos de 3 mm en el lóbulo medio (imágenes 203 y 214) de iguales características que en examen previo. No han aparecido nuevos nódulos. Superficies pleurales y pericardio sin alteraciones. Corazón de tamaño normal. Grandes vasos mediastínicos de trayecto y calibre normales. No se observa linfonodos mediastínicos mayores de 10 mm. Esqueleto torácico sin lesiones traumáticas ni destructivas.

Impresión:
Nódulos pulmonares derechos sin cambios.